TOMOGRAFÍA COMPUTADA DE TÓRAX
HALLAZGOS: Árbol traqueo-bronquial principal permeable, con leve engrosamiento bronquial difuso bilateral. Pulmones adecuadamente insuflados, sin imágenes de condensación ni nódulos. Atelectasia subsegmentaria del segmento medial del lóbulo medio. Engrosamiento pleuroparenquimatoso biapical. Superficies pleurales y pericardio sin alteraciones. Corazón de tamaño normal. Ateromatosis cálcica coronaria. Grandes vasos mediastínicos de trayecto y calibre normales. Ateromatosis cálcica aórtica. Algunos linfonodos infracarinales calcificados, de tamaño conservado. Cambios degenerativos de la columna dorsal. Hernia hiatal por deslizamiento.
IMPRESIÓN: Ateromatosis aortocoronaria. Hernia hiatal.